Informe de TC de tórax

Descripción de hallazgos:
Árbol traqueo bronquial principal permeable. Como variante anatómica se observa un lóbulo accesorio de la vena ácigos. Nódulos calcificados (imagen 204 e imagen 247), sin significado patológico. No se observan nódulos de aspecto sospechoso. No se identifican focos de condensación. No se observa derrame pleural. Corazón de tamaño normal. Pericardio sin alteraciones. No se observan linfonodos mediastínicos mayores a 10 mm. Fractura del tercer arco costal izquierdo, con leve aumento de partes blandas adyacentes. No se observan otras lesiones óseas traumáticas ni destructivas.

Impresión diagnóstica:
Examen sin evidencias de diseminación torácica. Fractura costal izquierda.